Informe de TC de tórax

Hallazgos:
Vía aérea principal permeable. Engrosamiento difuso las paredes bronquiales e impactaciones mucosas de la vía aérea distal de las bases pulmonares. Enfisema centrolobulillar destructivo avanzado, mayor que en estudio previo y paraseptal leve. Focos de relleno alveolar periféricos en los lóbulos inferiores, algo mayor a izquierda. Área de condensación nodular de 17 mm rodeada de vidrio esmerilado en el segmento anterior del lóbulo superior derecho, adyacente a la pleura mediastínica. Otro foco similar más pequeño en el segmento apicoposterior de lóbulo superior izquierdo. Nódulos de 6 mm en el segmento anterior del lóbulo superior derecho (imagen 65), de 10 mm en el segmento basal lateral del lóbulo inferior derecho (136) y de 5 mm en el segmento basal lateral del lóbulo inferior izquierdo (134); ninguno de los nódulos estaba presente en examen previo. Grandes vasos mediastínicos de calibre normal, extensas calcificaciones parietales aórticas y en troncos supraaórticos. Corazón de tamaño normal. Calcificaciones coronarias. No se observa derrame pericárdico. No se identifican adenopatías. Leve derrame pleural bilateral, mayor a izquierda. Acuñamiento de cuerpos vertebrales dorsales medios e inferiores, con alineamiento del muro posterior vertebral preservado. Secuela de fractura del cuerpo del esternón y secuelas de fracturas costales bilaterales.

Impresión:
Focos de condensación en lóbulos inferiores, pudieran ser de origen inflamatorio. Nódulos pulmonares bilaterales de naturaleza indeterminada. Enfisema pulmonar destructivo avanzado bilateral. Leve derrame pleural bilateral. Ateromatosis aortocoronaria.